Informe de TC de tórax
Antecedentes: Endoprótesis aórtica. By-pass carótido subclavio bilateral.
Descripción de hallazgos: Arco aórtico a derecha. Endoprótesis del cayado y aorta descendente proximal permeable, sin signos de filtración. Junto al lumen excluido la aorta en el cayado mide 57 mm de diámetro, similar a lo descrito en el estudio anterior del año 2014. El puente carótido-subclavio derecho está permeable, al igual que la arteria vertebral de este lado. Persisten ocluidos la arteria subclavia izquierda, la AC común izquierda y el puente carótida subclavio izquierdo. Clips de oclusión de la arteria sublavia en su origen donde previamente se observaba un endoleak. La carótida común izquierda se permeabiliza a través de colaterales, al igual que la arteria subclavia distal a la oclusión. Arteria vertebral izquierda permeable y calibre normal. Esta nace de una región de la subclavia izquierda proximal que está permeable. Corazón de tamaño normal. Tráquea y bronquios permeables, de calibre conservado. No se observan focos de condensación ni nódulos. Superficies pleurales normales.